Tomografía computada de tórax
Hallazgos: Traquea y bronquios principales permeables, pulmones bien expandidos, no se evidencian masas pulmonares. No observo nódulos pulmonares sospechosos. El corazón de y los vasos mediastínicos son de calibre y trayecto normal, sin demostrar adenopatías mediastínicas. No observo lesiones óseas de aspecto sospechosas. No hay derrame pleural ni pericárdico.
Impresión: Sin evidencia de diseminación torácica.